Tomografía computada de tórax

Descripción de hallazgos:
Examen limitado por artefacto de movimiento. Adecuado contraste de arteria pulmonar y ramas segmentarias. No se observan defectos de llene sugerentes de trombos. Arteria pulmonar de calibre normal, mide 25 mm en el tronco. Cámaras cardiacas de tamaño conservado, con relación VD/VI menor a 1. Leve derrame pericárdico. Árbol tráqueo-bronquial principal permeable. Grandes vasos mediastínicos de trayecto y calibre normales. Extenso derrame pleural derecho y moderado a izquierda, de baja densidad, sin tabiques, asociado a condensación atelectásica de los lóbulos medio e inferior derecho y de los segmentos basales del lóbulo inferior izquierdo. Opacidades pulmonares de distribución principalmente peribroncovascular bilaterales y confluentes en el lóbulo superior izquierdo. Imágenes nodulares parenquimatosas de hasta 12 mm en el lóbulo superior derecho. Múltiples adenopatías cervicales bilaterales, mediastínicas, retroperitoneales y mesentéricas de hasta 24 mm. Imágenes líticas multisegmentarias en cuerpos vertebrales dorsales y lumbares superiores, con fracturas por aplastamiento de algunos de ellos.

Impresión:
Examen negativo para tromboembolismo pulmonar. Múltiples adenopatías cervicales, mediastínicas, retroperitoneales y mesentéricas, concordantes con diagnóstico de referencia. Extenso derrame pleural derecho y moderado a izquierda asociado a atelectasia pasiva de lóbulo medio e inferior derechos y segmentos basales del lóbulo inferior izquierdo. Opacidades y nódulos pulmonares bilaterales que pudieran estar en contexto de enfermedad de base. Imágenes líticas vertebrales multisegmentarias compatibles con implantes secundarios.